INFORME DE TC DE TÓRAX

HALLAZGOS:
Tráquea y bronquios principales permeables. Pequeños nódulos calcificados de hasta 6 mm de diámetro en segmento apical del lóbulo superior derecho, de aspecto benigno. Banda atelectasica en el segmento lingular inferior. No se identifica derrame pleural. Pequeña calcificación aislada de 6 mm de diámetro en pleura derecha. No se observa neumotórax . Corazón de tamaño aumentado. No se identifica derrame pericárdico. Aorta de calibre conservado, con múltiples placas de ateroma calcificadas en su pared. Calcificación de las arterias coronarias. No se observa linfonodos mediastínicos mayores de 10 mm de diámetro. Se observa múltiples fracturas costales mínimamente desplazadas en los arcos costales izquierdos, 6, 7, 8, 9 y 10 .

IMPRESIÓN:
Fracturas costales izquierdas Ateromatosis cálcica de la aorta y de las arterias coronarias. Pequeños nódulos calcificados en el lóbulo superior derecho de aspecto benigno.